Tomografía computada de tórax

Hallazgos:
Árbol tráqueo-bronquial principal permeable. Grandes vasos mediastínicos de trayecto y calibre normal. Calcificaciones ateromatosas parietales de aorta torácica. Pulmones bien insuflados. Opacidad lineal del LID sugerente de foco de condensación atelectasico. Otras opacidades del segmento superior, basal lateral y posterior del LID, y del segmento basal posterior del LII. Calcificación de 4 mm en el lóbulo medio. No se observa derrame pleural ni neumotórax. No se observa linfonodos mediastínicos aumentados de tamaño. Corazón de tamaño normal. Disminución de la densidad hepática.

Impresión diagnóstica:
Condensaciones subsegmentarias bibasales, según lo descrito, de aspecto neumónico. Ateromatosis aortica. Calcificación de aspecto benigna del lóbulo medio. Esteatosis hepática.